Antecedentes:
Síncope en estudio.

Hallazgos:
Aorta torácica de trayecto y calibre conservado. Placas de ateroma en la pared de aorta que se distribuyen principalmente en el cayado y aorta descendente, con algunas placas de morfología irregular. Troncos supraaórticos permeables, con placas de ateroma que no determinan estenosis severa. En la arteria vertebral izquierda es dominante. Estenosis mayor de 50% en el origen de la arteria vertebral derecha. Placas de ateroma en la circulación coronaria. Destaca una placa de ateroma con remodelación positiva y estenosis al menos moderada en el tronco de la coronaria izquierda. También se observa un pérdida de definición del contraste en el tercio medio de la coronaria derecha que sugiere una estenosis importante a este nivel. Corazón de tamaño normal. No se observan adenopatías hiliares o mediastínicas. Tráquea y bronquios permeables. Leve engrosamiento bronquial bilateral. Leve dilatación bronquial cilíndrica basal derecha No se observan focos de condensación o nódulos sospechosos. No se observa derrame pleural. Bandas atelectásicas basales derechas.

Impresión:
Enfermedad ateromatosa coronaria con lesiones significativas en el tronco izquierdo y coronaria derecha. Aterosclerosis aórtica y de troncos supraaórticos. Estenosis de arteria vertebral derecha en su origen.